HALLAZGOS:
Aneurisma de aorta abdominal operado en 2016. Se compara con examen de agosto de 2018. Hallazgos. Aorta torácica permeable, con algunas placas de ateroma calcificadas y no calcificadas parietales en el arco y aorta descendente distal, varias de superficie ulcerada. No se observa flap de disección, hematoma intramural ni cambios inflamatorios periaórticos. Raíz aórtica de calibre normal. La aorta ascendente alcanza hasta 40 mm de diámetro mayor. Troncos supraaórticos permeables, elongados, con algunas placas ateromatosas no calcificadas que no determinan estenosis significativa. El origen de las arterias coronarias es normal. Corazón de tamaño normal. No se observa derrame pericárdico. Algunas calcificaciones en arteria coronaria izquierda. El tronco arterial pulmonar mide 29 mm. No se observaron adenopatías ni derrame pleural. Vía aérea principal permeable, con secreciones en el lumen de la tráquea. Leve dilatación bronquial bibasal, con algunos tapones mucosos. No se observa focos de condensación. No se observa nódulos de carácter sospechoso. Leve enfisema pulmonar paraseptal. Sin lesiones óseas de carácter agresivo.

IMPRESIÓN:
Leve dilatación aorta ascendente, estable. Ateromatosis aortocoronaria. Bronquiectasias bibasales. Leve enfisema pulmonar.